TOMOGRAFÍA COMPUTADA DE TÓRAX

HALLAZGOS:
Examen con buena opacificación de la arteria pulmonar y sus ramas. Artefacto de movimiento respiratorio que dificulta la interpretación. Imagen hipodensa central en ramas de la arteria pulmonar para el segmento anterior del lóbulo superior izquierdo y otras imágenes similares en ramas subsegmentarias izquierdas sugerentes de trombos. Tronco de la arteria pulmonar de 30 mm de diámetro. Cámaras cardiacas de tamaño conservado, con relación VD/VI < 1. No se observa derrame pericárdico. Calcificaciones coronarias. Calcificaciones aórticas parietales. No se observa linfonodos mediastínicos aumentados de tamaño. Árbol traqueo-bronquial principal permeable. Cambios quirúrgicos en el pulmón derecho, aparentemente lobectomía media inferior. Condensación masiforme hipodensa de gran parte del pulmón derecho, que se extiende al hilio ipsilateral. Además, en la región anterior presenta nódulos centrolobulillares algunos con morfología de "árbol en brote", así como en el segmento posterior. Foco de relleno alveolar peribroncovascular en el lóbulo inferior izquierdo. Nódulo pulmonar sólido de 8 mm en el segmento anterior del lóbulo superior izquierdo (imagen 112). Engrosamiento pleural anterosuperior derecho. Pequeñas condensaciones asociadas a bronquiolectasias por tracción en la las regiones mediales de ambos pulmones, sugerente de cambios post actínicos. El arco costal posterior de la séptima costilla derecha presenta un área osteoblástica delimitada y hay discreta alteración de la estructura ósea de otros arcos costales. No se observa fracturas.

IMPRESIÓN DIAGNÓSTICA:
Tromboembolismo pulmonar segmentario izquierdo de aspecto agudo, sin signos de sobrecarga ventricular derecha. Condensación masiforme pulmonar derecha de aspecto neoplásico. Pequeño foco de relleno alveolar del lóbulo inferior izquierdo y signos de bronquiolitis infecciosa del pulmón derecho. Nódulo pulmonar sólido del lóbulo superior izquierdo, de naturaleza indeterminada. Compromiso osteoblástico costal derecho, inespecífico, debe ser de origen secundario. Ateromatosis aortocoronaria.